Hallazgos:
Examen técnicamente adecuado, con buena opacificación de la arteria pulmonar y sus ramas. No se observan defectos de llene en el árbol arterial pulmonar compatibles con trombos. Tronco de la arteria pulmonar de 19 mm de diámetro. Cámaras cardiacas de tamaño conservado, con relación VD/VI < 1. Grandes vasos mediastínicos de calibre y trayecto conservados. No se observan linfonodos mediastínicos aumentados de tamaño. Pericardio sin alteraciones. No se observa derrame pleural. Árbol traqueo-bronquial principal permeable. Pulmones sin imágenes de condensación ni nódulos mayores de 4 mm. Finas bandas atelectásicas bibasales y opacidades lineales en segmentos posteriores de ambos lóbulos inferiores, estos últimos posiblemente por hipoventilación por decúbito. Esqueleto torácico sin lesiones.

Impresión diagnóstica:
Examen sin evidencias de tromboembolismo pulmonar.